TC de tórax
Hallazgos: Artefacto de movimiento respiratorio, que degrada la calidad de la imagen. Vía aérea central permeable. Contenido hipodenso en bronquios segmentarios y subsegmentarios del lóbulo inferior derecho, posiblemente secreciones. Persiste derrame pleural derecho con algunos lóculos y discreto realce en las hojas pleurales, de mayor cuantía que en estudio previo. Atelectasia y condensación parcial del lóbulo inferior derecho. Bandas atelectásicas en lóbulo medio y fenómenos atelectásicos en el lóbulo inferior izquierdo. No se observa neumotórax. Grandes vasos mediastínicos de calibre y trayecto conservados. Corazón de tamaño conservado. Linfonodos mediastínicos retrotraqueales, paratraqueales inferiores e hiliares derechos y subcarinales de hasta 11 mm.
Impresión diagnóstica: Derrame pleural derecho loculado, de mayor cuantía que en examen previo. Atelectasia y condensación parcial del lóbulo inferior derecho. Linfonodos mediastínicos e hiliares derechos levemente aumentados de tamaño.